Tomografía computada de tórax

Hallazgos:
Vía aérea principal permeable. No se observan focos de condensación ni nódulos pulmonares mayores de 3 mm. No se observa derrame pleural. Grandes vasos mediastínicos de trayecto conservado. Pequeñas placas de ateroma parcialmente calcificadas en tronco arterial braquiocefálico. Defectos de llene centrales y dilatación que compromete las ramas segmentarias anterior del lóbulo superior y basales del lóbulo inferior a derecha, con extensión a ramas subsegmentarias, compatibles con trombos, en este estudio no angiográfico. Corazón de tamaño normal. Linfonodos mediastínicos de tamaño normal.

Impresión:
Examen sin evidencias de diseminación secundaria. Signos de tromboembolismo pulmonar segmentario y subsegmentario derecho, sin sobrecarga ventricular.